INFORME DE TC DE TÓRAX
HALLAZGOS: Vía aérea central principal permeable. Leve engrosamiento bronquial. No identifico focos de condensación ni nódulos pulmonares mayores de 5 mm. Bandas atelectásicas en el lóbulo inferior derecho. Corazón de tamaño normal. Imagen de posible reemplazo adiposo septal apical, sugerentes de secuela de infarto de miocardio. Extensas calcificaciones en vasos coronarios. Aorta torácica de calibre normal en todos sus segmentos, sin calcificación parietal significativa en aorta ascendente. Placas ateromatosas hipodensas en el arco aórtico y aorta descendente. Troncos vasculares supraaórticos de origen convencional, permeables y de calibre conservado. Algunas placas parietales calcificadas en arteria subclavia izquierda. Tronco de la arteria pulmonar de calibre normal. Pericardio fino, sin derrame ni adherencias fijas a la pared anterior del tórax. Distancia amplía del borde posterior del esternón a la pared del VD. No se observa derrame pleural. Solución de continuidad de ambos hemidiafragmas en su aspecto posterior (hernias de Bochdalek). No identifico adenopatías mediastínicas. Esqueleto torácico sin lesiones agresivas.
IMPRESIÓN: Ateromatosis aórtica, sin placas parietales significativas en aorta ascendente. Ateromatosis de vasos coronarios, con imagen sugerente de secuela de infarto al miocardio.